Informe de TC de tórax

Descripción de hallazgos:
Árbol tráqueo-bronquial principal permeable. Grandes vasos mediastínicos de trayecto y calibre normal. Nódulo solido de 5 mm en el segmento apical del lóbulo superior derecho. Escasos elementos de fibrosis cortical en el lóbulo inferior derecho, secundario a osteofitos de cuerpos vertebrales dorsales. No se observa derrame pleural. No se observa linfonodos mediastínicos aumentados de tamaño. Linfonodos mediastínicos calcificados, Corazón de tamaño normal.

Impresión diagnóstica:
Pequeño nodulo pulmonar calcificado de naturaleza indeterminada.